Antecedentes clínicos:
Obs. Neumonia por Covid.

Hallazgos:
Artefacto de movimiento e hipoinsuflación, que limitan la calidad imagen. Vía aérea central principal permeable. Opacidades en vidrio esmerilado bilaterales más evidentes hacia lóbulos superiores y en regiones medias, de distribución peribronquial y algunas periféricas. En lóbulos inferiores se agregan además bandas parenquimatosas y algunos pequeños focos de condensación que predominan hacia el aspecto posterior. Superficies pleurales y pericardio sin alteraciones. Corazón de tamaño global conservado, con posible crecimiento de cavidades izquierdas. Calcificaciones en vasos coronarios. Tronco de la arteria pulmonar de calibre normal. Aorta torácica de calibre normal. Linfonodos mediastínicos menores de 10 mm. Esqueleto torácico sin lesiones agresivas. Excreción renal del medio contraste.

Impresión:
Hallazgos altamente sospechosos de neumonía covid 19. Calcificaciones coronarias y posible crecimiento de cavidades izquierdas.